Hallazgos: Tráquea y bronquios principales permeables, leve engrosamiento parietal bronquial difuso. Persisten de similar forma y tamaño (5 mm) los nódulos sólidos descritos en los estudios previos, se ubican en el segmento apicoposterior del LSI y segmento superior del LII (Imágenes 185 y 180, respectivamente). No han aparecido otros nódulos. No se observa condensación, derrame pleural ni neumotórax. Trazas de enfisema pulmonar centroacinar. Bandas atelectásicas en el segmento superior del lóbulo inferior derecho. Adenopatía subcarinal de 15 mm, con calcificación gruesa excéntrica, sin cambios. Ha aparecido una adenopatía supraclavicular izquierda de 12 mm; otros linfonodos mediastínicos menores de 10 mm. Corazón de tamaño normal. Sin derrame pericárdico. Grandes vasos mediastínicos de trayecto y calibre normal. Ateromatosis calcificada de aorta y vasos coronarios. Esqueleto torácico sin lesiones infiltrativas ni traumáticas evidentes. Marcapasos bicameral en la región pectoral izquierda con extremo distal de los electrodos en la orejuela derecha y tercio apical del ventrículos derecho. Reservorio quimioterapia en pared torácica anterior derecha, con extremo de catéter en vena cava superior.
Impresión diagnóstica: Nódulos en LSI y LII sin cambios significativos respecto al estudio previo. Aparición de una adenopatía supraclavicular izquierda. Adenopatía subcarinal de similar tamaño y características. Ateromatosis aortocoronaria.